Tomografía computada de tórax

Hallazgos:
Tráquea y bronquios de calibre normal, permeables. Leve enfisema pulmonar paraseptal. Opacidades en vidrio esmerilado y reticulares en los lóbulos inferiores de distribución parcheada, predominantemente peribroncovasculares, asociadas a bronquiectasias y bronquiolectasias por tracción, sin panalización, acompañadas escaso retículo y vidrio esmerilado en língula y lóbulo medio, que han permanecido estables respecto a examen previo y comprometen menos del 20% del parénquima pulmonar. Focos de engrosamiento pleuropulmonar apicales bilaterales, inespecíficos y sin cambios. No se observa áreas de condensación ni nódulos pulmonares sospechosos. No hay evidencia de derrame pleural. Corazón de tamaño normal. Calcificaciones en arterias coronarias. Arteria pulmonar de calibre conservado. Aorta de calibre y trayecto normales. No se identifica adenopatías mediastínicas ni axilares. Persiste dilatación esofágica con contenido alimentario en su interior. No se observa lesiones óseas destructivas. Calcificaciones puntiformes en los senos renales, sin hidronefrosis.

Impresión:
Enfermedad pulmonar intersticial fibrosante, sin variación respecto del control previo, posiblemente NSIP en contexto de su enfermedad de base. Dilatación esofágica, también relacionada a enfermedad de base. Leve enfisema pulmonar. Ateromatosis coronaria. Nefrolitiasis bilateral no obstructiva.